Hallazgos: Árbol traqueo-bronquial principal permeable. Secreciones endobronquiales y engrosamiento parietal bronquial difuso. Han disminuido en extensión y densidad las condensaciones y opacidades en vidrio esmerilado bilaterales, persistiendo pequeños focos de condensación periféricos apicales derechos y en el segmento basal anteromedial del lóbulo inferior izquierdo, el resto del compromiso corresponde a vidrio esmerilado parcheado peribroncovascular. Leve engrosamiento septal bilateral liso. Leve derrame pleural derecho, con algunas burbujas de gas en su interior y realce pleural difuso, de menor cuantía. Líquido pleural laminar a izquierda. Corazón y vasos mediastínicos sin cambios. Vías venosas centrales yugulares con extremos distales en vena cava superior. No se observa linfonodos mayores de 10 mm. Esqueleto torácico sin lesiones. Sonda enteral con extremo distal en cuerpo gástrico.
Impresión: Leve hidroneumotórax derecho, de menor cuantía. Significativa disminución del compromiso pulmonar multifocal. Resto del estudio sin cambios significativos que consignar.